Tomografía computada de tórax
Hallazgos: Aorta torácica de calibre normal en todos sus segmentos. Presenta leve calcificación parietal en aorta ascendente y descendente, siendo moderada en arco y región sinusal aórtica. Troncos vasculares supraaórticos de configuración y calibre habitual, con algunas placas calcificadas en origen de arterias subclavias. Corazón de tamaño normal. Calcificaciones en vasos coronarios. Minina cantidad líquido pericárdico. No se observan adherencias del pericardio a la pared anterior del tórax. Distancia del borde posterior del esternón a la pared del ventrículo derecho de 12 mm. Tronco la arteria pulmonar de calibre normal, mide 26 mm. Vía aérea central principal permeable. Parénquima pulmonar sin focos de condensación. Atelectásica parcial del lóbulo medio y língula. Opacidad nodular en vidrio esmerilado apical izquierda de 3 mm (imagen 27). No se identifican adenopatías mediastínicas. Esqueleto torácico sin lesiones agresivas. Linfonodos calcificados subcarinales e hiliares derechos. Calcificaciones esplénicas.
Impresión diagnóstica: Ateromatosis aortocoronaria y de vasos supraaórticos. Mínimo derrame pericárdico. Pequeño nódulo subsólido apical izquierdo.